HALLAZGOS: Tráquea permeable de configuración normal. Atelectasia pasiva del pulmón derecho, secundaria a múltiples imágenes de derrame pleural loculado, los lóculos de mayor tamaño de hasta 7 cm que impresionan estar de similares características que en estudio previo. Engrosamiento difuso de septos interlobulillares derechos y engrosamiento bronquial compatible con metástasis linfática. El nódulo descrito en el segmento ápico posterior del lóbulo superior izquierdo y en el segmento superior del lóbulo inferior izquierdo se encuentran de similares características que en estudio previo. Aorta torácica, arteria pulmonar y troncos arteriales supraaórticos, permeables y de calibres normales. Corazón de tamaño normal, no se identifica derrame pericárdico. Las adenopatías mediastínicas descritas en estudio previo, se encuentran sin variación. Se identifica adenopatía axilar izquierda de hasta 10 mm de diámetro en su eje menor, igual que en estudio previo. Múltiples lesiones líticas costales y a nivel de cuerpos vertebrales dorsales, de mayor tamaño que en estudio previo.
IMPRESIÓN: Derrame pleural loculado derecho asociado a atelectasia pulmonar pasiva de similares características que en estudio previo. Engrosamiento septal derecho con aspecto de una linfangitis carcinomatosa. Nódulos pulmonares izquierdos de naturaleza indeterminada, estables en comparación a estudio previo. Adenopatías mediastínicas y axilar izquierdas, también estables en comparación a estudio previo. Múltiples lesiones óseas líticas con características de implantes secundario, con mayor compromiso que en estudio previo.